TOMOGRAFÍA COMPUTADA DE TÓRAX

ANTECEDENTES CLÍNICOS:
Anemia en estudio. Se cuenta con angioTC de 2010.

HALLAZGOS:
Vía aérea principal permeable. No se observa focos de condensación. Nódulo pulmonar sólido con calcificación periférica de 6 mm en el segmento basal anterior del lóbulo inferior derecho, que no muestra cambios significativos respecto a estudio previo. No se observa derrame pleural. Superficie pleural lisa. Grandes vasos mediastínicos permeables. Dilatación de la aorta ascendente distal, alcanzado 55 x 53 mm, presenta un trombo parcialmente calcificado en su periferia que ha aparecido relativamente estable desde 2010. Placas de ateroma parcialmente calcificadas parietales aórticas y en troncos supraaórticos, lo que se encuentran elongados. Corazón aumentado de tamaño, especialmente por crecimiento de la aurícula izquierda. Calcificaciones coronarias. No se observa derrame pericárdico. Linfonodos mediastínicos de tamaño normal. Pequeña hernia hiatal por deslizamiento. Cambios degenerativos vertebrales multisegmentarios y fractura por aplastamiento del cuerpo vertebral T9, no presente en examen previo. Secuelas traumáticas costales bilaterales.

IMPRESIÓN:
Aneurisma de aorta ascendente, estable. Ateromatosis aortocoronaria. Nódulo pulmonar del lóbulo inferior derecho, estable, de aspecto benigno. Cardiomegalia. Aplastamiento de T9.